Informe de TC de tórax

Hallazgos:
No se observa neumotórax. No se observa derrame pleural. El árbol traqueo bronquial principal se observa permeable. Acentuada xifoescoliosis dorsal. No se observa fractura a nivel del esternón ni imagen sugerente de hematoma retroesternal. Aorta elongada con abundantes placas ateromatosas en sus paredes. Cámaras cardiacas discretamente aumentadas de tamaño. Calcificaciones en arterias coronarias. Marcapasos bicameral con electrodos en aurícula derecha y ventrículo derecho.